Tomografía computada de tórax

Hallazgos:
El esófago se encuentra distendido con disminución relativa de su calibre hacia distal, donde impresiona existir una masa a nivel del cardias. Árbol tráqueo-bronquial principal permeable. Grandes vasos mediastínicos de trayecto y calibre normal. Importante ateromatosis calcica de aorta descendente. En el vértice pulmonar izquierdo se identifican cicatrices fibroretractiles las que determinan la presencia de bronquiectasias por tracción, asociada a la presencia de un nodulo calcificado ipsilateral. Tenues opacidades en vidrio esmerilado en zonas gravitatorio dependientes de ambos pulmones, sugerentes de microaspiraciones. Nódulo paracisural de 4 mm en el segmento medial del lobulo medio. Nódulo de 4 mm en el segmento basal lateral del lobulo inferior derecho. Dos nódulos de 2 mm en el segmento lingular inferior. Nodulo de 2 mm en el segmento anterior del lóbulo superior izquierdo No se observa derrame pleural. No se observa linfonodos mediastínicos aumentados de tamaño. Corazón de tamaño normal.

Impresión:
Masa a nivel de la unión esófago gástrica, que determina acalasia secundaria. Los hallazgos descritos a nivel del vértice pulmonar izquierdo son secundarios más probablemente a tuberculosis antigua. Pequeños nódulos pulmonares de naturaleza indeterminada.